Hallazgos:
En la región cervical izquierda y clavicular se observa moderada cantidad de gas en los planos profundos que se extiende hacia la región superior del mediastino anterior. Se observa aumento de densidad del tejido adiposo en la región cervical, sin demostrarse una colección definida. Tubo de drenaje que ingresa por la región subcifoidea y asciende por el mediastino anterior hasta la región cervical previamente descrita. Hay cantidad de gas rodeando al tubo de drenaje. No se observan colecciones mediastínicas. Corazón y grandes vasos sin alteración. La tráquea muestra un defecto en la región posterior que se comunica con una colección aérea y con leve cantidad de líquido en la región del hemitórax superior derecho, alteraciones que estaban presente en estudio previo. Leve derrame pleural derecho. Condensación del lóbulo inferior derecho con disminución de volumen pulmonar. Moderado derrame pleural izquierdo, sin evidencias de loculación. Condensación en el lóbulo superior e inferior izquierdos, éste último con disminución de volumen. Linfonodos mediastínicos de tamaño normal.

Impresión diagnóstica:
Cervicotomía reciente. Drenaje de colecciones del mediastino anterior y cervicales. Rotura de la pared posterior de la tráquea con una colección aérea en la región superior del hemitórax derecho. Derrame pleural bilateral mayor a izquierda con condensación en los lóbulos inferiores asociado al derrame. Condensación en el lóbulo superior izquierdo que puede corresponder a neumonía.